Hallazgos:
Arbol tráqueo bronquial principal permeable. Grandes vasos mediastínicos de trayecto y calibre normal. Pulmones adecuadamente insuflados, sin imágenes de condensación. Persiste pequeño nódulo de 3 mm. en el segmento lateral del lóbulo medio. No se observan otros nódulos pulmonares. No se observa derrame pleural ni neumotórax. No se observa linfonodos mediastínicos aumentados de tamaño. Corazón de tamaño normal. No se observa derrame pericárdico. Como variante se observa costilla cervical bilateral.

Impresión:
Nódulo pulmonar del lóbulo medio de características indeterminadas. Resto del examen sin hallazgos de significado patológico.